Informe de TC de tórax

Hallazgos:
Árbol tráqueo-bronquial principal permeable. Grandes vasos mediastínicos de trayecto y calibre normal. Pulmones bien insuflados, sin imágenes de condensación ni nódulos. Enfisema paraseptal y centrolobulillar aislado. No se observa derrame pleural. No se observa linfonodos mediastínicos aumentados de tamaño. Corazón de tamaño normal. Linfonodos paracardiacos sin cambios.

Impresión:
Control linfoma sin evidencias de compromiso intratorácico. Enfisema centrolobulillar y paraseptal aislados.